INFORME DE TC DE TÓRAX
HALLAZGOS: Examen técnicamente limitado por artefacto de movimiento, sin embargo, existe buena opacificación de la arteria pulmonar y sus ramas. No se observan defectos de llene en el árbol arterial pulmonar compatibles con trombos. Tronco de la arteria pulmonar dilatado, mide 34 mm de diámetro. Cardiomegalia, a expensas de sus 4 cámaras, con relación VD/VI mayor a 1 y rectificación del tabique interventricular. No se observa derrame pericárdico. Persiste dilatación aneurismática de la aorta ascendente y flap de disección aórtica con origen en el cayado, asociado a cambios postquirúrgicos con instalación de prótesis vascular en la raíz de la aorta, sin cambios. Inmediatamente distal al nacimiento de arteria subclavia izquierda, se identifica un una dilatación sacular de la pared latero-inferior izquierda del lumen falso, de aproximadamente de 24 mm, con trombo parietal parcial, ya visible en TC previo. Ha aumentado el derrame pleural bilateral, con atelectasia casi completa del LII y parcial del LID. Árbol traqueo-bronquial principal permeable. No hay imágenes de condensación ni nódulos. Sonda enteral con extremo distal infradiafragmático. Resto sin cambios significativos.
IMPRESIÓN: Examen sin evidencias de tromboembolismo pulmonar actual. Disección aótica Stanford A, conocida, con prótesis vascular in situ. Imagen sacular dependiente del lumen falso en la aorta ascendente, hallazgos que se sugiere mantener en control. Cardiomegalia y signos de hipertensión pulmonar. Moderado derrame pleural bilateral, con atelectasia casi completa del LII y parcial del LID.